DESCRIPCIÓN DE HALLAZGOS: Examen técnicamente adecuado, con buena opacificación de la arteria pulmonar y sus ramas. No se observan defectos de llene en el árbol arterial pulmonar compatibles con trombos. Tronco de la arteria pulmonar mide 26 mm de diámetro. Corazón aumentado de tamaño a expensas de cámaras cardiacas izquierdas, con relación VD/VI < 1. Tenues calcificaciones coronarias. Grandes vasos mediastínicos sin alteraciones. Placas de ateroma calcificadas en el arco aórtico, aórta descendente y en vasos supraaórticos. No se observan linfonodos mediastínicos aumentados de tamaño. Leve derrame pleural bilateral, de predominio derecho, sin signos de loculación. Pericardio sin alteraciones. Tráquea y bronquios principales permeables. Discreto aumento grosor de las paredes bronquiales. Numerosas imágenes de impactación mucosa bronquial bilaterales. Opacidades en vidrio esmerilado bilaterales de interpretación incierta dado que el examen se obtuvo en espiración. Se insinúa un patron en mosaico en las bases que puede traducir algun grado de atrapamiento aéreo. Esqueleto torácico sin lesiones de aspecto agresivo
IMPRESIÓN DIAGNÓSTICA: Examen sin evidencias de tromboembolismo pulmonar. Enfermedad la vía aérea caracterizada por engrosamiento parietal e impactación mucosa bronquial. Leve derrame pleural bilateral. Cardiomegalia. Ateromatosis aortocoronaria y de vasos supraaórticos.